TC DE TÓRAX
HALLAZGOS: Tráquea y bronquios permeables, de calibre conservado. Extensas imágenes de fibrosis pulmonar caracterizados por opacidades lineales distribuidas en forma parcheada asociada a bronquiectasias por tracción y panalización que predomina en las regiones media y superiores de ambos campos pulmonares. Quistes pulmonares bilaterales de hasta 26 mm de diámetro. Las zonas de fibrosis comprometen tanto la regiones periféricas como peribroncovasculares. No se observan focos de condensación. La aorta ascendente mide 36 mm y la descendente 22 mm. El tronco de la arteria pulmonar principal mide 37 mm. Corazón aumentado de tamaño. Pericardio sin alteraciones. Linfonodos mediastínicos aumentados de tamaño de hasta 15 mm de diámetro menor. Ateroesclerosis aórtica.
IMPRESIÓN: Hallazgos compatibles con extensa fibrosis pulmonar con patrón inconsistente con UIP. Aumento de calibre del tronco de la arteria pulmonar que puede corresponder a una hipertensión pulmonar. Ateroesclerosis aórtica.